Informe de TC de tórax

Descripción de hallazgos:
Arbol traqueobronquial principal permeable. No se observa foco de condensación ni nódulos sólidos mayores de 3 mm. Superficie pleural sin alteraciones, sin derrame pleural. Moderado a severo derrame pericárdico con densidad líquida y sin engrosamientos evidentes de pericardio. Grandes vasos mediastínicos de trayecto conservado. Aorta ascendente mide 39 mm. Aorta descendente 27 y tronco de la arteria pulmonar 32 mm. Presenta ateromatosis cálcica distribuida en el cayado y la aorta descendente. Aterosclerosis de vasos coronarios. Esqueleto óseo con espondilosis dorsal.

Impresión:
Derrame pericárdico de moderada a severa cuantía. Ateromatosis aórtica y de arterias coronarias.